Tomografía computada de tórax
Hallazgos: Tráquea y bronquios principales permeables. Algunas secreciones en tráquea. Leve enfisema paraseptal y trazas de enfisema centrolobulillar. Se han agregado pequeños focos de condensación y densidades vidrio esmerilado bilaterales que comprometen todos los lóbulos, algunos de morfología redondeada y otros en bandas subpleurales que predominan en la periferia de ambos lóbulos inferiores y zonas medias. También existe en menor cuantía compromiso peribronquial. Se asocia leve engrosamiento de los septos a las zonas de vidrio esmerilado. Pericardio sin alteraciones. No se observa derrame pleural. Corazón de tamaño normal. Calcificaciones coronarias. Grandes vasos mediastínicos de trayecto y calibre conservado. Placas calcificadas en arco aórtico, aorta descendente y en vasos supraaórticos. Vía venosa subclavia izquierda, con extremo distal en vena cava superior. Linfonodos mediastínicos de tamaño normal. Esqueleto sin lesiones agresivas. Esplenomegalia.
Impresión: Neumonía multifocal con patrón compatible con covid 19. Resto del estudio sin nuevos hallazgos.